Tomografía computada de tórax

Descripción de hallazgos:
Árbol tráqueo-bronquial principal permeable. Pequeño divertículo traqueal. Grandes vasos mediastínicos de trayecto y calibre normal. Engrosamiento pleural biapical y lateral izquierdo de aspecto residual. No se observan imágenes de condensación ni nódulos. Pequeñas opacidades lineales basales izquierdas de aspecto secuelar. No se observa derrame pleural. No se observa linfonodos mediastínicos aumentados de tamaño. Corazón de tamaño normal. Aorta elongada, con calcificaciones parietales del arco aortico. Signos de espondilosis dorsal.

Impresión diagnóstica:
Divertículo traqueal. Engrosamiento pleural de aspecto secuelar.